Informe de TC de tórax
Hallazgos: Vía aérea principal traqueo-bronquial permeable. Nódulo Pulmonar sólido (img. 87) en LM de 8 mm, adosado a la cisura, que no muestra cambios respecto a TC previa. Nódulo subpleural sólido (img.49) en LSI de 4 mm, estable, sin cambios. Superficies pleurales y pericárdicas sin alteraciones. Corazón de tamaño normal. Calcificaciones en arterias coronarias. Grandes vasos mediastínicos de trayecto y calibre normal. Calcificaciones en pared de aorta y sus ramas superiores. El tronco de la arteria pulmonar mide 23 mm. y la aorta ascendente mide 37 mm. No se observan linfonodos mediastínicos mayores a 10 mm. Esqueleto torácico sin alteraciones destructivas. Cambios degenerativos de segmentos de columna dorsal.
Impresión: Nódulos Pulmonares sin cambios respecto a examen previo. Ateromatosis Aortica y coronaria.